Hallazgos: Tubo endotraqueal con su extremo distal a 56 mm de la carina. Vía venosa central yugular derecha, con su extremo distal en la vena cava superior. Sonda enteral con su extremo distal en asas de intestino delgado. Árbol traqueo-bronquial principal permeable. Pulmones hiponsuflados, sin imágenes de condensación ni nódulos en las porciones visibles. Moderado derrame pleural bilateral, asociado a atelectasias pasivas de ambos lóbulos inferiores. Superficies pleurales y pericardio sin alteraciones. Corazón de tamaño aumentado. Grandes vasos mediastínicos de trayecto normal. Dilatación del tronco de la arteria pulmonar, de hasta 32 mm. No se observan linfonodos mediastínicos aumentados de tamaño. Esqueleto torácico sin lesiones.
Impresión: Moderado derrame pleural bilateral, asociado a atelectasias pasivas de ambos lóbulos inferiores. Cardiomegalia leve. Dilatación del tronco de la arteria pulmonar